TC de tórax
Descripción de hallazgos: Arbol tráqueo bronquial principal permeable. No se observan focos de condensación. Pequeños nódulos bilaterales menores a 4 mm. algunos calcificados, de aspecto benigno. Leve enfisema y algunas opacidades lineales de predominio basal posterior inespecíficas. Superficies pleurales y pericardio sin alteraciones. Corazón de tamaño normal. Aorta y tronco de la arteria pulmonar de calibre y trayecto habituales. No se observa linfonodos hiliares ni mediastínicos mayores a 10 mm. Esqueleto torácico sin lesiones obstructivas.
Impresión diagnóstica: Leve enfisema. No se observan adenopatías torácicas.